Informe de TC de tórax
Hallazgos: El tronco de la arteria pulmonar es de calibre aumentado (3.2 cm.). No se visualiza defectos de llene hasta el nivel subsegmentario. Corazón globalmente aumentado de tamaño pero sin dilatación del ventrículo derecho. Sonda marca paso con su extremo distal en la región apical del VD. No hay derrame pericárdico. Derrame pleural moderado bilateral. Hay una alteración marcada de la arquitectura pulmonar caracterizada por disminución de la densidad del parénquima y los lóbulos superior donde se muestra bandas retráctiles parenquimatosas, áreas de bronco-estenosis y engrosamiento de las paredes bronquiales, compatible con una alteración de la vía aérea de patrón obliterativo, posiblemente asociada a cambios cicatriciales . Septos interlobulillares engrosados en lóbulos inferiores con aspecto de edema intersticial. No hay adenopatías mediastínicas. Aorta extensamente calcificada.
Impresión: Cardiomegalia. Signos de edema intersticial y leve derrame pleural bilateral. No se demostró tromboembolismo pulmonar. Cambios cicatriciales en ambos lóbulos superiores, y alteración de la vía aérea de patrón obliterativo.